Descripción de hallazgos: Árbol tráqueo-bronquial principal permeable. Grandes vasos mediastínicos de trayecto y calibre normales. Se identifican múltiples placas ateromatosas en Aorta y vasos supraaorticos, de superficie irregular con multiples ulceraciones, especialmente en el arco. El tronco de la arteria pulmonar mide 29mm. Ya no son evidentes los trombos descritos en estudio anterior, persistiendo un mínimo defecto de llene en una rama para el segmento basal posterior derecho. Pulmones hipoinsuflados; persisten la condensación y atelectasia parcial de ambos lóbulos inferiores. Derrame pleural bilateral de similar cuantía. No se observa linfonodos mediastínicos aumentados de tamaño. Corazón de tamaño normal. Calcificación de arterias coronarias.
Impresión diagnóstica: Condensación y atelectasia parcial de lóbulos inferiores sin cambios significativos. Derrame pleural bilateral. Ateromatosis aorto-coronaria